TC de tórax
Descripción de hallazgos: Neumonía aspirativa, síndrome de edad, neumonía recurrente, estenosis esofágica. Hallazgos. Artefacto de movimiento respiratorio, que disminuye la calidad de imagen. Tráquea permeable. Contenido hipodenso en bronquio para el lóbulo superior derecho. Extensos focos de condensación que comprometen gran parte del lóbulo superior derecho, casi todo el lóbulo medio y los segmentos superior y basales anterior y lateral del lóbulo inferior derecho, asociados a nódulos centrolobulillares. No se observa focos de condensación a izquierda. Leve derrame pleural derecho. Grandes vasos mediastínicos permeables y de calibre normal. Corazón de tamaño normal, leve derrame pericárdico. Algunos linfonodos hiliares derechos levemente aumentados de tamaño hasta 12 mm. Pequeña hernia hiatal por deslizamiento.
Impresión diagnóstica: Extensa neumonía multifocal derecha. Considerar neumonía aspirativa. Leve derrame pleural derecho y leve derrame pericárdico. Pequeñas adenopatías hiliares derechas.